TC de tórax

Hallazgos:
Árbol traqueo-bronquial principal permeable. No se observa focos de condensación. Nódulos pulmonares sólidos de hasta 4 mm en LSI y en el LSD, permanecen sin cambios. Se han hecho evidentes dos opacidades nodulares pericisurales, posiblemente linfonodos intrapulmonares. No han aparecido otros nódulos. Disminución significativa de las atelectasias segmentarias en ambos lóbulos inferiores. Trazas de enfisema centrolobulillar. No se observa derrame pleural significativo. Corazón de tamaño normal. Pericardio sin alteraciones, con mínimo líquido pericárdico. Grandes vasos mediastínicos de trayecto y calibre normales. Escasas placas ateromatosas calcificadas en aorta y arteria subclavia izquierda. Vía venosa yugular derecha con extremo distal en vena cava superior. No se observa linfonodos mediastínicos aumentados de tamaño. Esqueleto torácico sin lesiones agresivas. Diminución del aumento de atenuación de las partes blandas de la región cervical inferior izquierda. No se identifican colecciones.

Impresión diagnóstica:
Pequeños nódulos pulmonares sólidos, sin cambios. Ateromatosis aórtica y de vasos supraaórticos Diminución significativa de las atelectasias basales.